Informe de TC de tórax
Hallazgos: Se cuenta con examen previo del 21/12/2010. Arbol tráqueo bronquial permeable. Los focos de condensaciónn pulmonar prácticamente han desaparecido, persistiendo solo pequeñas zonas de vidrio esmerilado residual. No se observan nuevos focos de condensación. Corazón de tamaño habitual. Aorta de trayecto y calibre normal. No se identifican adenopatías mediastínicas.
Impresión: Regresión prácticamente completa de los focos de condensación pulmonar.